Informe de TC de tórax

Descripción de hallazgos:
Árbol tráqueo-bronquial principal permeable. Tubo endotraqueal en adecuada posición. Grandes vasos mediastínicos de trayecto y calibre normal. Aorta ascendente mide 30 mm, la descendente 25 mm y la arteria pulmonar 22 mm. Vía venosa central con extremo distal en vena cava superior. Pequeñas opacidades en vidrio esmerilado en segmento lateral del LMD. Derrame pleural de moderada cuantía bilateral. Condensaciones atelectasicas bibasales. No se observa linfonodos mediastínicos aumentados de tamaño. Corazón de tamaño normal.

Impresión diagnóstica:
Derrame pleural bilateral de moderada cuantia asociado a condensaciones atelectasicas. Escasos focos pulmonares derechos en vidrio esmerilado posiblemente de origen inflamatorio-infeccioso.